Informe de TC de tórax
Descripción de hallazgos: Árbol traqueobronquial principal permeable. Grandes vasos mediastínicos de trayecto y calibre normal. Ha disminuido el compromiso pulmonar difuso evidenciado en examen previo, persistiendo algunas áreas de opacidad en vidrio esmerilado en el lóbulo medio y língula. Neumatoceles aislados en ambos lóbulos superiores. Pequeños nódulos pulmonares bilaterales, sin cambios respecto a TC previo. No se observa derrame pleural. En el hilio izquierdo ha aumentado de tamaño una adenopatía, alcanzando un diámetro de 14 mm, con centro hipodenso. No se observan adenopatías mediastínicas. Corazón de tamaño normal. Adenopatías retroperitoneales.
Impresión diagnóstica: Disminución significativa del compromiso pulmonar respecto a TC previa. Pequeños nódulos pulmonares bilaterales de aspecto indeterminado. Adenopatías hiliares izquierdas y retroperitoneales.